TOMOGRAFÍA COMPUTADA DE TÓRAX
HALLAZGOS: Árbol tráqueo-bronquial principal permeable. Tubo endotraqueal con su extremo distal a 3,5 cm de la carina. Catéter venoso central derecho con su extremo distal en vena cava superior, el catéter venoso izquierdo se encuentra con su extremo distal en la unión entre la vena subclavia con la vena yugular común izquierda. Leve aumento del derrame pleural izquierda, con aparición de derrame pleural derecho leve. Aumento de las condensaciones de ambos lóbulos inferiores. Nódulo calcificado de 2mm de diámetro en segmento apicoposterior del LSI. Resto del examen sin variaciones con respecto al estudio previo.